TC de tórax

Hallazgos:
Vía aérea principal permeable. No se observa focos de condensación ni nódulos sospechosos. Se ha resuelto en vidrio esmerilado descrito en el estudio previo. No se observa derrame ni engrosamientos pleurales sospechosos. Corazón de tamaño normal. Ateromatosis coronaria y stent coronarios. Aorta y arteria pulmonar de trayecto y calibre conservado. Placas de ateroma parietales aórticas parcialmente calcificadas. No se observan linfonodos mediastínicos aumentados de tamaño. No se identifica lesiones óseas traumáticas ni destructivas. Catéter de reservorio en región pectoral izquierda con extremo distal en vena cava superior.

Impresión:
Control de cáncer de colon sin evidencias de diseminación secundaria intratorácica. Ateromatosis aortocoronaria.